Informe de TC de tórax
Antecedentes clínicos de linfoma no Hodgkin T en control. Se dispone de tomografía computada del 2017 para comparar. Hallazgos. Tráquea y bronquios de calibre normal, permeables. No se han agregado lesiones nodulares pulmonares ni áreas de condensación. Persisten atelectasias en lóbulo medio y língula. No se han agregado derrame pleural. Corazón de tamaño normal. Arteria pulmonar de calibre conservado. Vena cava superior permeable. Catéter de quimioterapia subclavio izquierdo con extremo distal en vena cava superior. La masa de partes blandas del mediastino posterior visible previamente prácticamente ha desaparecido, persiste en su lugar un tejido con densidad partes blandas prevertebral de 8 mm de espesor máximo. No se han agregado adenopatías mediastínicas ni axilares. No se identifica lesiones óseas.
Impresión: Se ha resuelto masa de mediastino posterior, persistiendo escaso tejido de partes blandas residual. No hay compromiso de diseminación en tórax por su enfermedad base en la actualidad. Resto del examen sin variaciones que consignar.